TC de tórax
Descripción de hallazgos: Tráquea y bronquios principales permeables. Estructuras vasculares mediastínicas de trayecto y calibre normales. No se observa linfonodos mediastínicos aumentados de tamaño. Corazón de tamaño normal. Derrame pericárdico laminar. No se observan nódulos pulmonares sospechosos. Catéter subclavio izquierdo con su extremo distal en vena cava superior. Pequeña hernia diafragmática posterior derecha, con contenido adiposo sin signos de complicación.
Impresión diagnóstica: Control de neoplasia de colon sin evidencia de diseminación intratorácica.